Hallazgos: Cánula endotraqueal en posición adecuada. Sonda transesofágica avanzada hasta estómago. Catéter yugular derecho con su extremo distal en unión cavo auricular . Línea venosa yugular izquierda con su extremo distal en vena cava superior. No se observa neumotórax. Derrame pleural laminar a izquierda, con pequeño lóculo en el sector basal y posterior. No se observa engrosamiento ni realce de las dos hojas pleurales con el medio contraste. Foco de condensación y bandas atelectásicas en lóbulo inferior izquierdo y língula. Pequeño foco de condensación periférico en el vértice del lóbulo superior izquierdo. Tráquea bronquios principales permeables. Grandes vasos mediastínicos de trayecto y calibre normales. No se observa linfonodos mediastínicos aumentados de tamaño.
Impresión: Hallazgos compatibles con neumonía multifocal y pequeño derrame pleural encapsulado basal izquierda.